TC de tórax

Hallazgos:
Vía aérea traqueobronquial permeable. Derrame pleural izquierdo loculado, con contenido denso hasta 60UH. Atelectasia de lóbulo inferior izquierdo, con engrosamiento intersticial. Superficies pericárdicas sin alteraciones. Corazón de tamaño normal. Grandes vasos mediastínicos de trayecto normal. Carótida izquierda de trayecto alongado. Tronco de la arteria pulmonar mide 28 mm, la aorta ascendente mide 33 mm. Adenopatías mediastínicas de hasta 10 mm. prevascular y en hilio izquierdo. Esqueleto torácico sin lesiones destructivas. Cambios degenerativos a nivel de la columna torácica. Con elementos de artrodesis.

Impresión diagnóstica:
Derrame pleural izquierdo loculado, con caracteristicas de hemotorax. Adenopatías mediastinicas.